Tomografía computada de tórax
Hallazgos: Tubo traqueal con extremo distal en bronquio fuente derecho. Árbol traqueo-bronquial principal permeable. Ascenso leve del hemidiafragma izquierdo. Atelectasias subsegmentarias basales izquierdas. Opacidades en vidrio esmerilado y bandas en base derecha de aspecto atelectásico. Pulmones sin focos de condensación ni nódulos sospechosos. Pericardio sin alteraciones. No se observa derrame pleural significativo. Cambios posquirúrgicos de revascularización miocárdica con LIMA a DA y puentes coronarios. Corazón de tamaño normal. Calcificaciones en vasos coronarios. Grandes vasos mediastínicos de trayecto y calibre normales. Ateromatosis mixta de la aorta torácica y en vasos supraaórticos. Arteria carótida izquierda nace del tronco arterioso braquiocefálico como variante anatómica. No se observan linfonodos mediastínicos aumentados de tamaño. Esqueleto torácico sin lesiones agresivas evidentes. Cambios degenerativos de la columna dorsal. Pequeñas calcificaciones en mama derecha.
Impresión diagnóstica: Intubación monobronquial, se avisa a médico residente. Enfermedad ateromatosa de vasos coronarios. Ateromatosis aórtica y de vasos supraaórticos.